Informe de TC de tórax

Hallazgos:
Tráquea y bronquios permeables. Atelectasia de segmentos basales izquierdos y subsegmentarias basales derechas y en língula. No se observa nódulos sospechosos. Leve derrame pleural izquierdo, sin cambios. Grandes vasos del mediastino de trayecto y calibre conservado. Pequeño defecto de llene lineal en vena yugular y tronco venoso braquiocefálico a derecha. Corazón de tamaño normal. Linfonodos hiliares y mediastínicos de tamaño normal. Vía venosa con extremo insinuado en vena cava superior, sin cambios. Sonda enteral con extremo en estómago. Catéter de derivación subcutáneo torácico anterior derecho.

Impresión:
Signos de trombosis venosa yugular derecha parcial. Resto del examen sin cambios.